TC DE TÓRAX

HALLAZGOS:
Tráquea y bronquios principales permeables. Parénquima pulmonar bien insuflado, no se demostró imagen de consolidación ni nódulos sospechosos. Pequeñas bullas subpleurales apicales bilaterales. Corazón, estructuras vasculares en mediastino de calibre y trayecto conservados. No observo derrame pleural ni pericárdico. No hay adenopatías mediastínicas. Reservorio subcutáneo en pared torácica superior derecha, extremo distal del catéter en vena cava superior. No se demostró lesiones óseas destructivas.

IMPRESIÓN:
Sin evidencia de diseminación torácica de primario conocido.